Tomografía computada de tórax
Descripción de hallazgos: Tráquea y bronquios principales permeables. Esófago discretamente dilatado. Múltiples opacidades de predominio peribrocovasculares en la regiones medias y basales de ambos campos pulmonares, bronquiectasias y bronquiolectasias por tracción bilaterales, de predominio basal, con respeto subpleural asociadas patrón reticular y algunas imágenes de vidrio esmerilado. No se observa panalización. Múltiples condensaciones nodulares en campo pulmonar derecho adyacente a la cisura mayor y que compromete los tres lóbulos. Enfisema paraseptal y centrolobulillar de predominio en lóbulos medios y superiores, con quistes subpleurales confluentes, de hasta 48 mm de diámetro mayor. Linfonodos mediastínicos aumentados de tamaño. Aorta de calibre y trayecto conservados. Dilatación del tronco de la arteria pulmonar de hasta 31 mm y de arterias segmentarias, sin imagen sugerente de trombos. Dilatación de ventrículo derecho y engrosamiento de su pared. Cardiomegalia a expensas de las cámaras derechas. No se observa derrame pericárdico. Esqueleto torácico sin lesiones traumáticas ni destructivas. Cambios degenerativos de columna dorsal.
Impresión diagnóstica: Focos de condensación nodulares en el pulmón derecho sugerentes de proceso inflamatorio - infeccioso. Enfermedad pulmonar intersticial, con elementos de fibrosis, no consistente con UIP, de predominio peribroncovascular, sugerentes de neumonía organizada fibrosante, siendo necesario considerar colagenopatía dentro de los diagnósticos diferenciales. Enfisema pulmonar. Signos sospechosos de hipertensión pulmonar.